Informe de TC de tórax
Hallazgos: Tráquea y bronquios principales permeables. Divertículo traqueal posterolateral derecho de 14 mm, no complicado. No se observan focos de condensación ni nódulos pulmonares. Superficies pleurales sin alteraciones. Corazón de tamaño normal. Pericardio fino. Pequeñas calcificaciones en arterias coronarias Grandes vasos mediastínicos de trayecto y calibre normal. Ateromatosis aórtica. Catéter reservorio de quimioterapia infraclavicular derecho, con extremo en vena cava superior. No se observan linfonodos aumentados de tamaño. Esqueleto tóracico sin lesiones traumáticas ni destructivas. Anastomosis esófago enteral, sin masas adyacentes.
Impresión: Sin evidencia de diseminación torácica. Ateromatosis aortocoronaria.